Descripción de hallazgos: Árbol traqueo bronquial principal permeable. Vasos mediastínicos de calibre y trayecto normal con placas de ateroma calcificadas en aorta y en tronco de ramas principales. Pulmones adecuadamente insuflados. No se observan signos de neumotórax ni imágenes de condensación. No se observa derrame pleural. No se observa linfonodos mediastínicos aumentados de tamaño. Corazón de tamaño normal. Nódulos tiroideos derechos.
Impresión: Examen sin evidencias de diseminación intra torácica de patología de base. Nódulos tiroideos.